Tomografía computada de tórax
Descripción de hallazgos: Vía aérea principal permeable. Leve enfisema paraseptal y centrolobulillar, de predominio en el lóbulo superior izquierdo, sin cambios. Persisten sin variaciones los nódulos sólidos bilaterales en los segmentos lingular inferior y basales derechos de hasta 8 mm (imágenes 252, 176 y 168). Nódulos sólidos de hasta 6 mm en los segmentos superior y basales del lóbulo inferior izquierdo (imágenes 208, 271, 276) sin cambios. Atelectasias subsegmentarias en el segmento superior del lóbulo inferior izquierdo y en ambas bases. No se observan imágenes de condensación. No hay evidencia de derrame pleural ni pericárdico. Corazón de tamaño normal. Grandes vasos mediastínicos de calibre conservado. Placas marginales calcificadas en el arco aórtico y vasos supraaórticos. Leve prominencia de arterias bronquiales. No se observa linfonodos mediastínicos aumentados de tamaño. Esqueleto torácico sin lesiones infiltrativas. Cambios degenerativos multisegmentarios en la columna dorsal. Reservorio de quimioterapia supraclavicular izquierdo, con extremo distal del catéter en vena braquiocefálica, sin cambios. Hernia hiatal por deslizamiento.
Impresión diagnóstica: Nódulos pulmonares sólidos bilaterales, sin variaciones significativas con respecto a estudio previo. Leve enfisema pulmonar paraseptal y centrolobulillar, sin cambios. Ateromatosis calcificada aórtica y de vasos supraaórticos.